INFORME DE TC DE TÓRAX
DESCRIPCIÓN DE HALLAZGOS: Examen técnicamente adecuado, con buena opacificación de la arteria pulmonar y sus ramas. No se identifican defectos de llene en el árbol arterial pulmonar compatibles con trombos. Dilatación del tronco de la arteria pulmonar, mide 33 mm. Relación VD/VI menor a 1. Los troncos supraaórticos muestran trayecto y calibres conservados. Placas de ateroma calcificadas en los troncos supraaórticos, arco aórtico, aorta descendente y coronarias. Corazón aumentado de tamaño, de preferencia en la aurícula derecha. Mínimo derrame pericárdico. Linfonodos paratraqueales inferiores izquierdos aumentados de tamaño de hasta 14 mm. Arbol tráqueo bronquial principal permeable. Pulmones regularmente insuflados. Leve enfisema centrolobulillar de predominio en ambos lóbulos superiores, con algunos quistes aislados de hasta 12 mm. Engrosamiento del intersticio axial y periférico, que traduce edema intersticial. No se identifican focos de condensación ni nódulos pulmonares mayores a 5 mm. Leve derrame pleural bilateral mayor a derecha asociado a atelectasia pasiva parcial de los lóbulos inferiores. Cambios degenerativos multisegmentarios en el esqueleto torácico.
IMPRESIÓN DIAGNÓSTICA: Examen sin evidencias de tromboembolismo pulmonar. Cardiomegalia, de preferencia en las cavidades derechas. Leve derrame pleural bilateral mayor a derecha, asociado a atelectasia pasiva parcial de los lóbulos inferiores. Signos de edema intersticial. Ateromatosis cálcica aórtica, troncos supraaórticos y coronarias.